INFORME DE TC DE TÓRAX
HALLAZGOS: Árbol tráqueo-bronquial principal permeable. Arteria subclavia derecha aberrante (cruza la línea media por detrás del esófago). Pulmones bien insuflados, sin sombras de condensación ni nódulos. Escasas imágenes de enfisema centrolobulillar y paraseptal. Tenues densidades centrolobulillares en ambos lobulos superiores. No se observa derrame pleural ni neumotórax. No se observa linfonodos mediastínicos aumentados de tamaño. Corazón de tamaño normal. Imagen cálcica de 7 mm en la vesícula biliar, que puede corresponder a colelitiasis.
IMPRESIÓN: Escaso enfisema pulmonar. Densidades centrolobulllares que pueden corrresponder a bronquiolitis respiratoria ¿tabaquismo? Probable colelitiasis.